Informe de TC de tórax
Descripción de hallazgos: Tráquea, bronquios principales permeables, no hay lesiones endoluminales ni evidencia de bronquiectasias. Enfisema pulmonar de carácter leve de predominio en el lóbulos superiores. Persiste nódulos pulmonares bilaterales en similar número y tamaño que en estudios previos, a modo de ejemplo un nódulo de 5 mm en el segmento lateral del lóbulo inferior derecho, y nódulos paracisurales de 4 mm en el lóbulo superior derecho y lóbulo medio, que corresponden a los de mayor tamaño, no han variado de tamaño. El resto de los nódulos pulmonares permanecen estables. Bandas atelectásicas en ambos lóbulos inferiores. Aorta torácica de calibre normal pero tortuosa. Silueta cardiaca de tamaño normal. Extensas calcificaciones en arterias coronarias. Calcificación del arco aórtico. No observo adenopatías mediastínicas. Pericardio fino. En cortes abdominales se observa neumobilia. No hay derrame pleural.
Impresión diagnóstica: Nódulos pulmonares bilaterales, que han permanecido estables en tamaño y número respecto a control previo (año 2008, lo que sugiere que se tratan de granulomas).